Tomografía computada de tórax

Hallazgos:
Aorta torácica elongada, de calibre normales. No se identifican signos de disección aórtica. Múltiples placas ateromatosas calcificadas y blandas del callado aórtico y de la aorta descendente. Discreta hiperdensidad parietal de la aorta descendente, arciforme, algo mayor en el aspecto lateral izquierdo. Algunas imágenes sugerentes de ulceras penetrantes de hasta 3 mm. Ateromatosis calcificada en el tercio proximal de la arteria subclavia derecha, que determina estenosis aproximadamente un 30%. Ateromatosis calcificada aórtica, origen de arteria subclavia izquierda, arterias coronarias y en plano valvular aórtico. Discreta dilatación del tronco de la arteria pulmonar, que mide hasta 35 mm aproximadamente. Resto de los grandes vasos mediastínicos, sin alteraciones Leve cardiomegalia, a expensas de aumentado de tamaño de la aurícula izquierda. No se observan adenopatías mediastínicas. No se observa derrame pleural ni derrame pericardico. Árbol traqueo-bronquial principal permeable. Algunas bronquiectasias subsegmentarias, en los segmentos basal posterior y lateral del lóbulo inferior izquierdo. No se identifican focos de condensación ni nódulos pulmonares de aspecto sospechoso. Bandas atelectásicas subsegmentarias basales izquierdas No se identifican zonas óseas torácicas destructivas

Impresión diagnóstica:
Ateromatosis aortoilíaca calcificada del callado de la aorta y la aorta descendente, asociado algunas imágenes sugerentes de úlceras penetrantes, con imagen arciforme hiperdensa parietal de la aorta descedente que podría corresponder a un hematoma mural. Ateromatosis calcificada en origen de la arteria subclavia derecha sin estenosis significativa. Leve cardiomegalia, a expensas de dilatación de aurícula izquierda. Bronquiectasias y bandas atelectásicas subsegmentarias en lóbulo inferior izquierdo.